TOMOGRAFÍA COMPUTADA DE TÓRAX

HALLAZGOS:
Arbol traqueobronquial principal permeable. Gruesa banda atelectásica que compromete el segmento lingular inferior, pequeña atelectasia plana basal medial a derecha. No observo áreas de condensación ni signos de compromiso intersticial. En el mediastino no se evidencia adenopatías, distensión del receso pericádico retroaórtico. Aorta y la arteria pulmonar de calibre normal. Corazón de tamaño normal. No observo alteraciones pericárdicas. No hay derrame pleural ni pericárdico. En forma incidental en los cortes que incluyen abdomen se ve una estructura vascular dilatada a nivel del hígado, que corresponde a una comunicación entre la vena cava inferior y la rama izquierda posterior de la vena porta, probablemente remanente de circulación fetal.

IMPRESIÓN:
Atelectasias a nivel de la língula y lóbulo inferior derecho. No observo signos de compromiso pulmonar intersticial. Remanente de la comunicación venosa porto-cava.